TC DE TÓRAX
HALLAZGOS: Árbol tráqueo-bronquial principal permeable. Grandes vasos mediastínicos de trayecto y calibre normal. No se observa signos de diseccion ni dilataciones aneurismaticas. Pulmones bien insuflados, sin sombras de condensación ni nódulos. Tenues bandas lineales con densidad en vidrio esmerilado, bibasales, inespecificas. No se observa derrame pleural. No se observa linfonodos mediastínicos aumentados de tamaño. Algunos pequenos linfonodos calcificados en hilio izquierdo. Corazón de tamaño normal.
IMPRESIÓN DIAGNÓSTICA: Examen sin hallazgos patológicos.